Hallazgos: Vía aérea principal permeable. Bandas atelectásicas bibasales, de leve menor cuantía. No se observa nódulos ni focos de condensación. Trazas de enfisema centroacinar. Grandes vasos mediastínicos de calibre normal. Corazón de tamaño normal. Engrosamiento difuso del pericardio, sin cambios. No se observa derrame pleural. Engrosamientos pleurales ovalados bilaterales en los recesos posteromediales, de bordes lisos, que han aumentado levemente de tamaño respecto a tomografía previa. No se observa lesiones óseas de tipo agresivo.
Impresión: Engrosamientos pleurales y pericárdico, posiblemente en contexto de enfermedad de base, los engrosamientos pleurales de discreto mayor tamaño.